INFORME DE TC DE TÓRAX
DESCRIPCIÓN DE HALLAZGOS: Árbol traqueobronquial principal permeable. Engrosamiento de las paredes bronquiales en forma difusa. Tapones mucosos subsegmentarios bilaterales. Patrón en mosaico que se acentúa en adquisición en espiración, con áreas de atrapamiento aéreo. Finas bandas atelectásicas bibasales. No se observan imágenes de condensación ni nódulos sospechosos. Superficies pleurales y pericardio sin alteraciones. Corazón de tamaño normal. Grandes vasos mediastínicos de calibre y trayecto normales. No se observa linfonodos mediastínicos aumentados de tamaño. Esqueleto torácico sin lesiones de aspecto agresivo.
IMPRESIÓN: Cambios inflamatorios bronquiales y atrapamiento aéreo sugerentes de enfermedad de la vía aérea pequeña.